Tomografía computada de tórax
Antecedentes: Neoplasia pulmonar. Control. Se compara con TC previo del 23/12/2015.
Hallazgos: Tráquea y bronquios tanto permeables. En el bronquio fuente derecho se observa una imagen nodular de 3 mm, no presente en examen previo. Cambios post quirúrgicos de lobectomía superior izquierda. Bandas de aspecto cicatricial basales bilaterales. No se observan focos de condensación ni nódulos sospechosos. Tenue opacidades centrolobulillares en las regiones superiores, sin cambios respecto a estudio previo. Pequeños nódulos pulmonares en el lóbulo inferior derecho de hasta 4 mm, también sin cambios. No se observa derrame pleural. Aorta torácica de trayecto y calibre normal. Tronco de arteria pulmonar de calibre conservado. Corazón de tamaño normal. Leve cantidad de líquido pericárdico, sin cambios. No se observan linfonodos mediastínicos o hiliares aumentados de tamaño. Clips quirúrgicos en la región hiliar izquierda. No se observan lesiones óseas. Tiroides aumentada de tamaño en forma difusa.
Impresión: Pequeño nódulo en bronquio fuente derecho, inespecífico, pudiera corresponder a secreciones o a engrosamiento parietal. Resto del examen sin cambios significativos.